TC de tórax

Hallazgos:
Aorta torácica de calibre y trayecto conservados en todos sus segmentos. No se observa engrosamiento parietal, dilataciones aneurismáticas ni realces patológicos. Segmento Medida (mm) Anillo valvular aórtico 24,2 x 19,6 Porción sinusal 27,5 Unión sino-tubular 19 Aorta ascendente proximal 19 Aorta ascendente distal 18,5 Istmo 16,5 Aorta descendente 12,4 Tronco de la arteria pulmonar de 20,3 mm de diámetro. Corazón de tamaño normal. No se observa derrame pericardico. No se observan linfonodos mediastinicos aumentados de tamaño. Árbol traqueo-bronquial principal permeable. Parénquima pulmonar sin imágenes de condensación. Nódulo solido pulmonar de 4 mm en el segmento basal lateral del LID. Nódulo subsolido de 4 mm en el segmento superior del LII No se observa derrame pleural. Esqueleto torácico sin lesiones óseas destructivas. Los troncos supraaórticos presentan origen convencional, son permeables en el segmento evaluable, sin engrosamiento parietal.

Impresión:
Aorta torácica sin alteraciones morfológicas, en especial no se observa cambios inflamatorios de su pared. Pequeños nódulos pulmonares de aspecto indeterminado